TC de tórax
Hallazgos: Vía aérea principal permeable. Tubo traqueal en posición baja, a nivel de la carina. Atelectasia completa de los lóbulos inferiores y de los segmentos posteriores de los lóbulos superiores. Vidrio esmerilado bilateral perihiliar, asociado a leve engrosamiento septal liso. Leve derrame pleural bilateral, algo mayor que en examen previo. No se observa neumotórax. El tronco arteria pulmonar mide 30 mm. Corazón de tamaño conservado, no se observa derrame pericárdico. Linfonodos mediastínicos normales. Sonda enteral avanzada a abdomen. Catéter central derecho con extremo distal en aurícula derecha y catéter izquierdo con extremo en vena subclavia izquierda. Algunos signos de edema del tejido adiposo subcutáneo de la pared toracoabdominal. No se observa lesiones óseas de aspecto agresivo. Várices periesofágicas.
Impresión: Atelectasia completa de los lóbulos inferiores. Vidrio esmerilado bilateral, impresiona como primera posibilidad manifestación de edema pulmonar. Leve derrame pleural bilateral, mayor que en examen previo. Tubo traqueal en posición baja.